TC de tórax

Antecedentes:
Cáncer vesical, nódulo pulmonar, sospecha de segundo primario. No se cuenta con examen.

Hallazgos:
Tráquea y bronquios principales permeables. Engrosamiento difuso las paredes bronquiales. Impactaciones mucosas en la vía aérea distal, especialmente en lóbulos inferiores. No se observa focos de condensación. Enfisema paraseptal leve y centrolobulillar confluente. Nódulo pulmonar de bordes espiculados peribroncovascular y periférico en el segmento basal lateral del lóbulo inferior izquierdo, sólido, con broncograma aéreo, mide 23 x 19 mm, contacta la superficie pleural. Nódulo sólido redondeado de 7 mm en el segmento basal anteromedial del lóbulo inferior izquierdo (316). No se observa derrame pleural. Grandes vasos mediastínicos permeables. Extensas placas de ateroma calcificadas y no calcificadas parietales aórticas, en arco y aorta descendente. Las placas hipodensas presentan superficie irregular, ulcerada. Trombo hipodenso parcialmente oclusivo en el origen de la arteria subclavia izquierda. Corazón de tamaño normal. Extensas calcificaciones en arterias coronarias. No se observa derrame pericárdico. Calcificaciones en el plano valvular mitral. Sin lesiones óseas de carácter agresivo. No se observaron adenopatías. Marcapasos en pared torácica izquierda anterior, con extremos de electrodos en orejuela derecha y tercio apical del VD.

Impresión diagnóstica:
Nódulo pulmonar periférico del lóbulo inferior izquierdo, de aspecto neoplásico, considerar primario pulmonar. Pequeño nódulo del lóbulo inferior izquierdo, de naturaleza indeterminada. Extenso enfisema pulmonar. Ateromatosis aortocoronaria, con placas de aspecto vulnerable aórticas y trombo en el origen de la arteria subclavia izquierda.